Descripción de hallazgos:
La tráquea presenta contenido intraluminal en su aspecto distal, observándose permeable en su aspecto inferior, al igual que los bronquios principales. Foco de condensación de bordes nodulares y especulados en segmento ápicoposterior del lóbulo superior izquierdo, que impresiona de aspecto neoplásico. Engrosamiento del intersticio peribroncovascular perihiliar bilateral que se extiende hacia la periferia pulmonar asociándose a septos engrosados, principalmente a derecha, derrame pleural bilateral de carácter moderado a derecha y leve a izquierda y cardiomegalia a expensas de cavidades izquierdas, en el contexto de edema pulmonar agudo. Nódulo de 10 mm de diámetro en el segmento anterior del lóbulo inferior derecho, de aspecto inespecífico. Múltiples áreas de enfisema centrolobulillar y paraseptal predominantemente hacia los ápices pulmonares. Aorta aumentada de calibre en su porción descendente, llega a medir 34 mm de diámetro y presenta múltiples calcificaciones parietales asociadas placas ulceradas. No se observa linfonodos mediastínicos aumentados de tamaño. Leve derrame pericárdico. Electrodos de marcapaso con sus extremos distales en aurícula y ventrículo derechos.

Impresión:
Condensación en el segmento ápicoposterior del lóbulo superior derecho que impresiona de aspecto neoplásico. Engrosamiento peribroncovascular asociado a derrame pleural bilateral mayor a derecha y cardiomegalia en el contexto de edema pulmonar agudo. Nódulo pulmonar en el lóbulo inferior derecho de aspecto inespecífico. Enfisema pulmonar de predominio apical Aneurisma de la aorta torácica descendente asociado a ateromatosis cálcica ulcerada. Leve derrame pericárdico.